TC DE TÓRAX
DESCRIPCIÓN DE HALLAZGOS: Aorta permeable. No se observa imágenes parietales espontáneamente densas ni flap de disección. Presenta algunas placas de ateroma parcialmente calcificadas parietalesn a nivel del arco. No se observa placas en la aorta ascendente. Troncos supraaórticos permeables, algo elongados. Tronco celíaco, arteria mesentérica superior y arterias renales permeables a nivel de su origen. La raíz de la aorta presenta las siguientes medidas: - Plano valvular: 24 mm. - Región sinusal: 39 mm. - Unión sinotubular: 28 mm. - Aorta ascendente: 27 mm. - Istmo: 20 mm. - Aorta descendente: 22 mm. Arteria pulmonar permeable y de calibre normal a nivel del tronco. Corazón de tamaño normal. Extensas calcificaciones en arterias coronarias. Calcificaciones en plano valvular aórtico. No se observa linfonodos mediastínicos mayores de 10 mm. Vía aérea principal permeable. Pulmones adecuadamente insuflados, sin imágenes de condensación. Algunos nódulos pulmonares subpleurales bilaterales de hasta 4 mm. No se observa derrame pleural ni neumotórax. Pequeña calcificación lineal suprarrenal derecha.
IMPRESIÓN: Ateromatosis cálcica aórtica leve y severa en arterias coronarias. Nódulos pulmonares subpleurales bilaterales, de naturaleza indeterminada. Valvulopatía aórtica. Calcificación en glándula suprarrenal derecha, inespecífica.